TOMOGRAFÍA COMPUTADA DE TÓRAX
DESCRIPCIÓN DE HALLAZGOS: Tráquea y bronquios permeables. No se observan nódulos pulmonares. Bandas atelectásica en la língula. La aorta ascendente mide 30 mm y la descendente 26 mm. Calcificaciones parietales aórticas. Importante cantidad de calcio coronario. Gruesas calcificaciones en el anillo de la válvula mitral. Ventrículo izquierdo prominente. Linfonodos mediastínicos de tamaño normal. Placas calcificadas en el tronco braquio cefálico derecho y origen de la arteria subclavia izquierda.
IMPRESIÓN: Ateromatosis aórtica y de arterias coronarias. Calcificación del anillo de la válvula mitral.